Informe de TC de tórax
Hallazgos: Tráquea y bronquios principales permeables. Grandes vasos mediastínicos de trayecto y calibre normales. Pequeña calcificación en el plano de la válvula aórtica. Calcificaciones en arteria coronaria derecha. Stent en arteria coronaria DA. Corazón de tamaño normal. Pericardio fino. Fina banda atelectásica en las bases pulmonares. No se observan nódulos pulmonares sospechosos. A nivel de las dos últimas asas de alambres de esternotomía, la pared libre del VD se observa cercana al esternón.